Descripción de hallazgos:
Examen limitado por artefacto de movimiento respiratorio en las bases. Árbol traqueo bronquial principal permeable, dilatación secuelar postero-lateral derecha de tráquea sin cambios. Secreciones traqueales. Pulmones hipoinsuflados. Ha aparecido un foco de condensación en segmento superior del LID y otros más pequeños en los segmentos basales del mismo lóbulo. Atelectasia completa del LII y parcial del lóbulo inferior derecho. No se observan nódulos pulmonares sospechosos. Derrame pleural laminar a derecha y leve a izquierda, conocido, ha disminuido el lóculo lateral del lóbulo superior izquierdo. Corazón de tamaño normal. Grandes vasos mediastínicos de calibre y trayecto normales. Linfonodos supraclaviculares izquierdos levemente aumentados de tamaño. Catéteres centrales periféricos bilaterales, el derecho con extremo distal en vena subclavia derecha y el izquierdo en vena cava superior. Sonda de alimentación con extremo distal en abdomen. Pequeño nódulo hipodenso de 7 mm en lóbulo derecho de la tiroides. No se observan lesiones óseas de carácter agresivo.

Impresión diagnóstica:
Aparición de focos de condensación en el lóbulo inferior derecho. Resto del examen sin variaciones significativas.